TC DE TÓRAX
HALLAZGOS: Árbol traqueo-bronquial principal permeable. No se observan focos de condensación. Pequeños nódulos pulmonares calcificados sin cambios desde agosto de 2019. No han aparecido nódulos sospechosos. Superficies pleurales y pericardio sin alteraciones. Corazón de tamaño normal. Grandes vasos mediastínicos de calibre conservado. Reservorio de quimioterapia pectoral derecho con extremo distal del catéter en vena cava superior. No se observan adenopatías mediastínicas, hiliares ni axilares. Esqueleto torácico sin lesiones de aspecto agresivo.
IMPRESIÓN DIAGNÓSTICA: Examen sin evidencias de diseminación torácica.